Informe de TC de tórax

Descripción de hallazgos:
Árbol traqueo-bronquial principal permeable. Campos pulmonares sin imágenes de condensación ni nódulos mayores a 5 mm. Opacidades reticulares bibasales posteriores. Superficies pleurales y pericardio sin alteraciones. Corazón de tamaño normal. Grandes vasos mediastínicos de trayecto normal. Dilatación de tronco de la arteria pulmonar de hasta 40 mm, en contexto de hipertensión pulmonar. Ateromatosis calcificada aorto coronaria. No se observan linfonodos mediastínicos aumentados de tamaño. Esqueleto torácico sin lesiones traumáticas ni infiltrativas evidentes.

Impresión diagnóstica:
Dilatación de tronco de la arteria pulmonar, traduciendo hipertensión pulmonar. Ateromatosis calcificada aorto coronaria.